TC de tórax
Hallazgos: Vía aérea central permeable. No se observan focos de condensación ni nódulos sospechosos. Leve enfisema paraseptal. Retículo subpleural de predominio en el aspecto posterior de los lóbulos inferiores, y en menor grado anterior del lóbulo medio y língula, asociado a bronquielectasias por tracción en lóbulos inferiores. Dudosa panalización incipiente en segmento superior del lóbulo inferior derecho. Superficies pleurales sin alteraciones. Corazón de tamaño normal. Grandes vasos mediastínicos de trayecto calibre normales. Ateromatosis cálcica leve de arteria subclavia derecha. No se observa adenopatías mediastínicas. Adenopatía hiliar derecha de 9 mm. Fractura del cuerpo del manubrio esternal de aspecto agudo, de rasgo principal transverso, no desplazada, con pequeña colección subperióstica retroesternal de 33 x 8 mm en el eje transverso y anteroposterior respectivamente. Fracturas antiguas consolidadas del sexto y séptimo arcos costales izquierdos.
Impresión: Fractura del manubrio esternal no desplazada con pequeña colección subperióstica. Signos de enfermedad pulmonar difusa de patrón mixto, con enfisema apical y con patrón de posible UIP en ambas bases. Adenopatía hiliar derecha, inespecífica. Secuela de fracturas costales izquierdas.